TC de tórax
Descripción de hallazgos: Vía aérea principal permeable. No se observa focos de condensación ni nódulos pulmonares sospechosos. Ascenso del hemidiafragma derecho. Atelectasias en banda bibasales. No se observa neumotórax ni derrame pleural significativo. Grandes vasos mediastínicos permeables. Corazón de tamaño normal, no se observa derrame pericárdico. No se identifica adenopatías mediastínicas. Algunos linfonodos paracardíacos de hasta 6 mm. Nódulos tiroideos hipodensos bilaterales. Esqueleto torácico sin lesiones traumáticas o infiltrativas.
Impresión: Atelectasias bibasales. Nódulos tiroideos.